Hallazgos: Vía aérea principal permeable. No se observa focos de condensación. Trazas de enfisema pulmonar centroacinar. Micronódulos subpleurales y pequeños nódulos pulmonares bilaterales de predominio superior, que han permanecido estables. No se observa nuevos nódulos. Superficie pleural lisa, sin derrame. Grandes vasos mediastínicos permeables. El tronco arteria pulmonar mide 29 mm. Corazón de tamaño conservado. No se observa derrame pericárdico. Calcificaciones en el plano valvular aórtico. Leve dilatación de arterias bronquiales. Linfonodos mediastínicos normales. Sin lesiones óseas de carácter agresivo.
Impresión: Examen sin variaciones significativas.